Descripción de hallazgos:
Árbol tráqueo-bronquial principal permeable. Grandes vasos mediastínicos de trayecto normal. Tronco de la arteria pulmonar de 32 mm Pulmones hipoinsuflados. Opacidad en vidrio esmerilado difuso, sin predominio craneo-caudal. Algunas por bronquiolectasias por tracción aisladas. Bronquiectasias de predominio apical, secuelares. No se observa derrame pleural. Adenopatías paratraqueales superiores e inferiores de hasta 13 mm en su eje menor. Cardiomegalia. Placas de ateroma calcificadas a nivel de aorta y arterias coronarias. Calcificaciones en el plano valvular áortico. Cambios degenerativos del esqueleto torácico.

Impresión:
Cambios de aspecto secuelar cicatricial en apex izquierdo, posiblemente secundaria a tbc. Signos de hipertensión pulmonar.. Adenopatías mediastínicas. Cardiomegalia. Ateromatosis aortica y de arterias coronarias. Imagen nodular renal izquierda, posiblemente quistica.